TC de tórax
Descripción de hallazgos: Árbol tráqueo-bronquial principal permeable. Leve dilatación bronquial en lóbulos inferiores. No se observa imágenes de condensación. En el segmento basal posterior del lóbulo inferior izquierdo, se identifica un nódulo subpleural de 5 mm (imagen 210). En el segmento basal lateral del lóbulo inferior derecho, se identifica dos nódulos de contornos angulados, que miden aproximadamente 13 mm y 8 mm, de ejes mayores (imagen 225 y 234). Otros pequeños nódulos bilaterales de hasta 4 mm. Superficies pleurales sin alteraciones. No se observa derrame. Corazón de tamaño normal. No se observa derrame pericárdico. Grandes vasos mediastínicos de calibre y trayecto normal. Ateromatosis calcificada aorto-coronaria. Linfonodos subcarinales, prevasculares y paracardíaco derecho de hasta 6 mm. Cambios degenerativos en la columna dorsal.
Impresión diagnóstica: Nódulos pulmonares bilaterales, de naturaleza indeterminada. Ateromatosis aortocoronaria.